Hallazgos: Examen técnicamente adecuado, con buena opacificación de la arteria pulmonar y sus ramas. Se observan defectos de llene central en la arteria para el lóbulo medio, y en la arteria para el segmento posterior del lóbulo inferior derecho, sugerentes de trombos agudos. No se observan otros defectos de llene en el árbol arterial pulmonar compatibles con trombos. Tronco de la arteria pulmonar de 26 mm de diámetro. Cámaras cardiacas de tamaño conservado, con relación VD/VI < 1. Grandes vasos mediastínicos sin alteraciones. Ateromatosis aórtica, coronaria y de troncos supraaórticos. No se observan linfonodos mediastínicos aumentados de tamaño. Superficies pleurales y pericardio sin alteraciones. Árbol traqueo-bronquial principal permeable. Secreciones en tráquea. Pulmones adecuadamente insuflados, sin imágenes de condensación ni nódulos sospechosos. Pequeño nódulo pericisural de en el segmento superior de lóbulo inferior derecho, que por su morfología y ubicación podría corresponder a un linfonodo. Escasas bandas atelectásicas bibasales. Esqueleto torácico sin lesiones de aspecto agresivo. Pequeña hernia hiatal. Leve ascitis, el resto del estudio abdominal evaluable no ofrece nuevos hallazgos relevantes que consignar.
Impresión: Signos de tromboembolismo pulmonar agudo en la arteria para el lóbulo medio y en una rama segmentaria del lóbulo inferior derecho. Ateromatosis aórtica, coronaria y de troncos supraaórticos. Hernia hiatal.